Informe de TC de tórax

Hallazgos:
Árbol traqueo-bronquial principal permeable. Pulmones moderadamente insuflados, sin imágenes de condensación ni nódulos. Atelectasias subsegmentarias pasivas de segmentos posteriores de ambos lóbulos inferiores por hipoventilación. Pequeña burbuja aérea en vena innominada. Corazón de tamaño normal. Grandes vasos mediastínicos de trayecto y calibre normales. No se observan linfonodos mediastínicos aumentados de tamaño. Fracturas costales posterolaterales, no desplazadas desde el 1er a 6to arco izquierdo. Fractura conminuta del tercio medial de la clavícula izquierda. Leve engrosamiento de la superficie pleural en relación a arcos costales fracturados. Pericardio sin alteraciones.

Impresión:
Fracturas costales izquierdas desde el 1º a 6º arco. Fractura conminuta de la clavícula izquierda.